HALLAZGOS:
Tráquea y bronquios permeables, de calibre normal. Pequeño nódulo de 3 mm en el segmento anterior del lóbulo superior derecho sin cambios. No han aparecido otros nódulos pulmonares. Opacidad lineal en el lóbulo superior derecho, de aspecto inflamatorio. Superficies pleurales normales. Grandes vasos de trayecto y calibre normal. Placa de ateroma calcificada en la pared aórtica y en arterias coronarias. Corazón aumentado de tamaño. Linfonodos mediastínicos normales.

IMPRESIÓN:
Ca gástrico operado. Sin hallazgos sugerentes de diseminación secundaria en el tórax.